TOMOGRAFÍA COMPUTADA DE TÓRAX

HALLAZGOS:
Vía aérea central permeable. Atelectasia cicatricial del LSD. Extenso vidrio esmerilado y focos de condensación en gran parte del pulmón derecho, especialmente el LSD y en segmentos basales del LII, con áreas de engrosamiento del intersticio inter e intralobulillar y dilatación bronquiolar periférica. Pequeño foco de vidrio esmerilado periférico apicoposterior en el LSI. Engrosamientos pleuroparenquimatosos en el LSI. Leve derrame pleural derecho. No observo neumotórax. Corazón aumentado de tamaño a expensas de cámaras izquierdas. Imagen hipodensa subendocardica anteroapical posiblemente de origen isquémico. Extensas calcificaciones coronarias y en plano valvular aórtico. Cambios de cirugía de revascularización miocárdica. Grandes vasos mediastínicos de trayecto y calibre normales. Ateromatosis aórtica y de vasos supraaórticos. Linfonodos calcificados hiliares bilaterales y subcarinal. Acuñamiento anterior del cuerpo de L1. Cambios degenerativos dorsales. Hemangiomas en cuerpos vertebrales de T6 y L1. Fracturas costales anteriores del 8vo al 10mo arcos costales anteriores izquierdos, con signos de consolidación en evolución. Cateter central derecho con extremo distal en unión cavo atrial. Alambres de esternotomía media. Imagen nodular hipodensa cortical renal derecha de 21 mm, indeterminada.

IMPRESIÓN:
Extenso vidrio esmerilado y focos de condensación bilaterales, posiblemente de origen inflamatorio infeccioso. Probable enfermedad pulmonar intersticial subyacente. Derrame pleural derecho leve. Dilatación de cámaras cardiacas izquierdas. Ateromatosis aortocoronaria y de vasos supraaórticos.